TOMOGRAFÍA COMPUTADA DE TÓRAX
HALLAZGOS: Situs solitus atrial, bronquial y visceral Aorta torácica con discreta dilatación a nivel del arco, el cual se encuentra en situación paratraqueal derecha, con un trayecto retrotráqueo-esofágico, con moderada elongación de su segmento descendente. Presenta la siguientes medidas: SEGMENTO MEDIDA (mm) Anillo Valvular 24 Porción Sinusal 33 Unión Sinotubular 27 Aorta Ascendente Proximal 28 Aorta Ascendente Distal 34 Arco Aórtico 41 Istmo 35 Aorta Descendente 34 Numerosas placas de ateroma parcialmente calcificadas, predominantemente en arco aórtico y porción descendente, destacando a este último nivel la presencia de una placa hipodensa, de superficie irregular, de 48 mm de longitud, que determina una estenosis no significativa. Como variante anatómica destaca la presencia de un origen aberrante de la arteria subclavia derecha. El tronco de la arteria pulmonar mide 29 mm de diámetro. Tronco braquiocefálico izquierdo disminuido de calibre en su porción más distal, con trayecto filiforme, asociado a la presencia de circulación colateral vía mamaria izquierda que determina su repermeabilización hacia segmentos más proximales. Corazón de tamaño normal. No se observa derrame pleural.Pericardio sin alteraciones. No se identifica linfonodos mediastínicos aumentados de tamaño. Árbol tráqueo-bronquial principal permeable. No se observa focos de condensación. No se identifica nódulos mayores de 4 mm. Esqueleto torácico sin lesiones traumáticas ni destructivas evidentes. Quistes hepáticos de aspecto simple, el mayor de ellos ubicado en el segmento II, mide 23 mm. Quistes renales bilaterales de aspecto simple, de hasta 10 mm a izquierda.
IMPRESIÓN: Arco aórtico derecha, con trayecto retrotráqueo-esofágico de la arteria subclavia izquierda. Dilatación del cayado aórtico. Ateromatosis aórtica y moderada elongación en la aorta descendente. Placa de ateroma compleja en la región media potencialmente inestable. Estenosis del tronco venoso braquiocefálico izquierdo y circulación colateral. Quistes hepáticos y renales de aspecto simple.